Hallazgos:
Árbol traqueo bronquial principal permeable. Engrosamiento bronquial bilateral con secreciones bronquiales. Ha aparecido una masa lobulada, de 35 mm en el segmento anterior del LSD que contacta ampliamente con la pleura y con el tejido adiposo del mediastino, sin poder precisar si existe una compresión o invasión. La lesión contacta con el bronquio del segmento anterior inmediatamente distal a su bifurcación y se ubica cercano a la vena cava superior, menor de 3 mm de esta. Colon de contraste la lesión es discretamente heterogénea. No se aprecian otros nódulos pulmonares de aspecto sospechoso ni imágenes de condensación. Persiste el área de patrón reticulado en el segmento posterior del lóbulo superior derecho, sin cambios. Adyacente a esta se identifica prominencia de la pleura con densidad de tejido adiposo. Bronquiolectasias aisladas en el lóbulo inferior derecho, también sin cambios. No se aprecia derrame pleural. Corazón de tamaño normal. Pericardio sin alteraciones. Grandes vasos mediastínicos de trayecto y calibre conservado. Placas ateromatosas hipodensas en aorta y vasos supraaórticos. Linfonodos mediastínicos prominentes, menores a 10 mm. Linfonodos cervicales inferiores izquierdos de hasta 8 mm en el eje menor, de menor tamaño que en estudio anterior. No se aprecia lesiones óseas traumáticas ni destructivas.

Impresión:
Masa pulmonar derecha de aspecto neoplásico. Plantean el diagnóstico diferencial entre una metástasis única y eventualmente una lesión primaria. Ateromatosis de la aorta y vasos supraaórticos.